Tomografía computada de tórax

Hallazgos:
Examen técnicamente adecuado, con buena opacificación de la arteria pulmonar y sus ramas. No se observa defectos de llene compatibles con trombos. Tenue hipodensidad central en la rama de la arteria pulmonar para el lóbulo medio, sin dilatación del vaso, compatible con artefacto por flujo. Tronco de la arteria pulmonar de 25 mm de diámetro, también presenta artefacto de flujo en su lumen. Cámaras cardiacas de tamaño conservado, con relación VD/VI < 1. Aorta de calibre conservado, con placas de ateroma mixtas. No se observan linfonodos mediastínicos ni hiliares aumentados de tamaño. Tampoco se observa derrame pleural ni pericárdico. Árbol traqueo-bronquial principal permeable. Pulmones sin imágenes de condensación ni nódulos sospechosos. Bronquiectasias quísticas aisladas en el lóbulo superior derecho. Imagen quística de 7 mm en segmento basal posterior del LII. Esqueleto torácico sin lesiones.

Impresión:
Examen sin evidencias de tromboembolismo pulmonar. Pequeñas bronquiectasias en lóbulo superior derecho. Ateromatosis aórtica.